Informe de TC de tórax
Hallazgos: Ascenso del hemidiafragma derecho. Vía aérea principal permeable. No se observa focos de condensación ni nódulos pulmonares sospechosos. Bandas atelectásicas bibasales. No se observa derrame pleural. Grandes vasos mediastínicos permeables y de calibre conservado. Várices periesofágicas. Corazón de tamaño normal. No se observa adenopatías. Esqueleto torácico sin lesiones infiltrativas. Leve disminución de altura del cuerpo vertebral T11.
Impresión: Várices periesofágicas.